HALLAZGOS:
Árbol traqueo-bronquial principal permeable. Bronquiectasias en el segmento superior del LII. Atelectasias subsegmentarias en LM y LID. No se observa imágenes de condensación. Numerosos nódulos sólidos, la mayoría paracisurales y subpleurales, algunos de ellos calcificados. A modo de ejemplo, nódulo sólido de 5 mm en el segmento basal lateral del LID (im 81) y otro nódulo de 8 mm subpleural en el aspecto mediastínico del segmento apical del LSD (im 43), sin cambios respecto a estudio previo. Escasos quistes enfisematosos bilaterales de hasta 9 mm. Superficies pleurales y pericardio sin alteraciones. No se observa derrame pleural. Corazón de tamaño normal. Aorta y arteria pulmonar de calibre normal. Linfonodos mediastínicos calcificados prevasculares, paratraqueales bilaterales y subcarinales de hasta 9 mm de diámetro menor. Esqueleto torácico sin lesiones traumáticas ni infiltrativas evidentes. Suturas metálicas en esófago distal y curvatura mayor gástrica, en relación cambios postquirúrgicos.

IMPRESIÓN:
Nódulos pulmonares bilaterales, estables en número y tamaño. Bronquiectasias en el segmento superior del LII. Linfonodos mediastínicos calcificados, de aspecto residual.